Hallazgos: Tráquea y bronquios principales permeables. Moderado a severo enfisema heterogéneo de distribución preferente centrolobulillar y predominio en lóbulos superiores. No se identifica derrame pleural ni pericárdico. Corazón de tamaño normal. Se aprecian STENTs coronarios izquierdos. Grandes vasos mediastínicos de trayecto y calibre conservado. Como variante de la normalidad se aprecia origen de la carótida común izquierda en el tronco braquiocefálico Ateromatosis aórtica y coronaria. No se identifican linfonodos mediastínicos aumentados de tamaño. No se observan lesiones óseas traumáticas ni de aspecto agresivo. Hernia de Bochdalek bilateral con protrusión de tejido adiposo y hernia hiatal mixta, ambas no complicadas.
Impresión diagnóstica: Moderado a severo enfisema pulmonar. Hernia de Bochdalek bilateral. Hernia hiatal mixta. Ateromatosis cálcica aórtica y coronaria.